Hallazgos:
Árbol tráqueo-bronquial principal permeable. Grandes vasos mediastínicos de trayecto y calibre normal. Ateromatosis cálcica aórtica. Pulmones levemente hipoinsuflados. En el segmento apicoposterior del lóbulo superior izquierdo se visualiza un nódulo de 29 mm espiculado, con densidad de partes blandas, que realza tras la administración de medio de contraste. Dos nódulos periféricos de 3 mm en el lóbulo superior derecho.. Leve enfisema paraseptal. Imágenes reticulares basales posteriores, probablemente en el contexto de fénomenos hipoventilatorios. No se observa derrame pleural. En ventana aortopulmonar se observa dos linfonodos de 8 mm en el eje menor. Corazón de tamaño normal.

Impresión:
Nódulo pulmonar de aspecto maligno, en el segmento apicoposterior del lóbulo superior izquierdo.